Informe de TC de tórax

Descripción de hallazgos:
Árbol traqueobronquial principal permeable. Aumento de calibre del tronco de la arteria pulmonar, mide 31 mm. El resto de los grandes vasos mediastínicos son de calibre y trayecto normal. Leve disminución de volumen de los campos pulmonares, mayor a izquierda, asociado a un patrón de opacidades lineales irregulares bilaterales, periféricas, de predominio caudal, presencia de retículo intralobulillar y de bronquiolectasias por tracción, sin cambios significativos. No se observa panal como rasgo predominante. Estos cambios no han variado en extensión, salvo discreto aumento del compromiso del segmento lateral del lóbulo medio; el componente en vidrio esmerilado del examen previo se ha definido como fibrosis. No se identifica focos de condensación ni nódulos pulmonares de aspecto sospechoso. Material de sutura en el pulmón derecho. No se observa derrame pleural ni pericárdico. Adenopatías paratraqueales inferiores derechas de hasta 11 mm Corazón de tamaño normal. No se observa lesiones óseas traumáticas o destructivas. Pequeña hernia hiatal por deslizamiento.

Impresión diagnóstica:
Enfermedad pulmonar intersticial difusa, con fibrosis, concordante NSIP, estable en extensión. Adenopatías paratraqueales inferiores derechas. Aumento de calibre del tronco de la arteria pulmonar, que puede traducir hipertensión pulmonar. Pequeña hernia hiatal.